INFORME DE TC DE TÓRAX

HALLAZGOS:
Examen técnicamente adecuado, con buena opacificación de la arteria pulmonar y sus ramas. Tenue defecto de llene periférico en arteria para segmento superior del lóbulo inferior derecho. Tronco de la arteria pulmonar de 26 mm de diámetro. Cámaras cardiacas de tamaño conservado, con relación VD/VI < 1. Grandes vasos mediastínicos sin alteraciones. Placas de ateromas complejas en el arco aórtico y aorta descendente. Leve dilatación de arteria bronquial derecha. No se observan linfonodos mediastínicos aumentados de tamaño. Superficies pleurales y pericardio sin alteraciones. Árbol traqueo-bronquial principal permeable. No se identifica imágenes de condensación ni nódulos de carácter sospechosos. Atelectasia parcial del segmento superior del lóbulo inferior izquierdo. Bandas atelectásicas subsegmentarias en ambos lóbulos inferiores. Esqueleto torácico sin lesiones traumáticas ni infiltrativas evidentes. Cambios degenerativos en la columna dorsal. Tiroides aumentada de tamaño, a expensas de un nódulo en el lóbulo derecho de hasta 27 mm de diámetro. Otro nódulo hipodenso en el aspecto superior del mismo lóbulo de 8 mm.

IMPRESIÓN DIAGNÓSTICA:
Signos de tromboembolismo pulmonar segmentario derecho subagudo. No se observan signos de sobrecarga ventricular derecha. Ateromatosis aórtica. Nódulos tiroideos.